Tomografía computada de tórax
Hallazgos: Árbol traqueo-bronquial principal permeable, con algunas secreciones en tráquea distal y ambos bronquios fuentes. Engrosamiento difuso de las paredes bronquiales. Impactaciones mucosas de la vía aérea distal, de predominio en ambos lóbulos superiores. Nódulos centrolobulillares mal definidos, algunos con morfología en árbol en brote, principalmente en segmento superior del LII y segmento apicoposterior del LSI, asociado a escasos focos de vidrio esmerilado peribroncovasculares, Mínimo enfisema centrolobulillar. No se observan imágenes de condensación ni nódulos sospechosos. Engrosamiento pleural apical. No se observa derrame pleural. Corazón de tamaño normal. Calcificación del anillo mitral. Pericardio sin alteraciones. Grandes vasos mediastínicos de trayecto y calibre normales. El tronco de la arteria pulmonar mide 26 mm. Leve ateromatosis calcificada de troncos supraaorticos. No se observan linfonodos mediastínicos aumentados de tamaño. Discretos cambios degenerativos en columna dorsal. Pequeña hernia hiatal por deslizamiento.
Impresión diagnóstica: Algunos signos de enfermedad de la vía aérea, y cambios de aspecto inflamatorio peribronquiales. Mínimo enfisema pulmonar. Pequeña hernia hiatal.